Tomografía computada de tórax
Hallazgos: Traqueostomía, bien posicionada, secreciones en el lumen de la tráquea. El compromiso pulmonar conocido no ha variado en extensión pero ahora corresponde fundamentalmente a vidrio esmerilado asociado a engrosamiento septal, con leve dilatación bronquiolar periférica en lóbulo medio y lóbulos superiores. Han disminuido los focos de condensación bilaterales, quedando sólo pequeños focos periféricos en el lóbulo superior derecho y peribroncovasculares en los lóbulos inferiores. Leve derrame pleural bilateral, mayor a izquierda. No se observa neumotórax. Catéteres centrales periféricos bilaterales, el derecho con extremo en vena cava superior y el izquierdo en vena innominada. El resto del examen sin nuevos hallazgos significativos que consignar.